Hallazgos: Árbol traqueo-bronquial principal permeable, con algunas secreciones en bronquios fuentes y fenómenos de impactación mucosa de la vía aérea periférica. Leve engrosamiento de las paredes bronquiales. Pequeñas bronquiectasias aisladas periféricas en el lóbulo superior derecho. No se observan imágenes de condensación ni nódulos sospechosos. Leve enfisema paraseptal bilateral. Superficies pleurales y pericardio sin alteraciones. Corazón de tamaño normal. Abundantes placas parietales calcificadas en aorta, troncos supraaorticos y coronarias. Grandes vasos mediastínicos de trayecto y calibre normales. Linfonodos subaórtico de 11 mm e hiliar derecho de 12 mm. Pequeña hernia diafragmática posterior izquierda, con contenido adiposo. Cálculo vesicular de 9 mm. Dilatación de la vía biliar intrahepática central y extrahepática hasta 10 mm en el colédoco, con imagen de cálculo de 3,5 mm a distal. Pequeño hemangioma en cuerpo vertebral D12.
Impresión: Leve enfisema pulmonar. Adenopatías subaórtica e hiliar derecha. Pequeñas bronquiectasias aisladas derechas. Colelitiasis. Coledocolitiasis asociada a leve dilatación de la vía biliar. Ateromatosis cálcica aorto-coronaria y de troncos supraaórticos.